Informe de TC de tórax
Descripción de hallazgos: Tráquea y los bronquios principales permeables. Parénquimas pulmonares de volumen y arquitectura normal, nódulo de 4 mm en el lóbulo inferior derecho. Pequeñas imágenes sugerentes de impactación mucosa bronquial. Corazón y vasos del mediastino de calibre y trayecto normal, no se demostró adenopatías mediastínicas. Fina banda atelectásica en lóbulo superior izquierdo hacia anterior. No observo derrames pleural ni pericardico.
Impresión: Pequeño nódulo pulmonar de aspecto indeterminado.